TC DE TÓRAX

DESCRIPCIÓN DE HALLAZGOS:
Artefacto por movimiento respiratorio, que degrada la calidad del estudio. Árbol tráqueo bronquial principal permeable. Pulmones hipoinsuflados. Leve enfisema paraseptal y centrollobulillar bilateral. Algunas opacidades en vidrio esmerilado bilaterales, que pueden estar en contexto de hipoinsuflación. Opacidades lineales, reticulares e irregulares periféricas. No se observa panal. Atelectasias subsegmentarias del lóbulo inferior izquierdo. No se observan focos de condensación. Pequeños nódulos de 3 mm en los segmentos apical del lóbulo superior derecho, ápicoposterior del lóbulo superior y superior del lóbulo inferior a izquierdo sin cambios. No se observan nódulos sospechosos. Superficies pleurales y pericardio sin alteraciones. Corazón de tamaño conservado. Calcificaciones en arterias coronarias. Grandes vasos mediastinos de trayecto conservado. Arteria pulmonar de 24 mm. Trombosis de aspecto crónico de la vena subclavia izquierda y del tronco venoso braquiocefálico izquierdo con desarrollo de circulación colateral en el mediastino. Linfonodos mediastínicos de tamaño conservado. Esqueleto torácico sin lesiones traumáticas ni sustitutivas.

IMPRESIÓN:
Leve enfisema pulmonar asociado a signos de enfermedad pulmonar intersticial. Pequeños nódulos pulmonares estables. Trombosis de aspecto crónico de venas subclavia y braquiocefálica a izquierda. Ateromatosis coronaria.